HALLAZGOS: En el mediastino superior se observa aumento de volumen heterogénea de la glándula tiroides a expensas del lóbulo derecho que mide 51 x 30 mm, destacando en su espesor una lesión solidoquística, tabicada, de bordes definidos y con calcificaciones gruesas. No se aprecia invasión categórica de las estructuras adyacentes por esta lesión, sin embargo comprime y desplaza la tráquea hacia la izquierda disminuyendo moderadamente su lumen. Se identifican además algunos linfonodos menores de 10 mm adyacentes. Bronquios principales de calibre normal. No se observan focos de condensación ni nódulos sospechosos. Bandas atelectásicas en lóbulo medio e inferior derecho. Superficies pleurales y pericardio sin alteraciones. No se observa linfonodos mediastínicos mayores de 10 mm. Corazón de tamaño normal. Aorta torácica tortuosa, con leve dilatación de la porción ascendente, que mide hasta 42 mm. Restantes segmentos de la aorta calibre normal. Placas ateromatosas calcificadas aórticas. Tronco de la arteria pulmonar aumentado de calibre, mide 36 mm. Arteria subclavia derecha aberrante con curso retro esofágico. Esqueleto torácico sin lesiones destructivas evidentes. Cambios degenerativos de columna vertebral. Hernia hiatal por deslizamiento.
IMPRESIÓN: Bocio multinodular intratorácico, que determina estenosis de la tráquea superior. Se sugiere evaluación dirigida. Dilatación del tronco de la arteria pulmonar. Arteria subclavia aberrante. Ateromatosis aórtica. Hernia hiatal.